Hallazgos: Árbol traqueo-bronquial principal permeable. No se observa imágenes de condensación. Dos nódulos de 3 mm en segmento basal posterior del lóbulo inferior derecho (imagen 196) y en la língula (imagen 185), sin cambios. Nódulos calcificados bilaterales benignos de hasta 6 mm, no han variado de tamaño. No se identifican nuevos nódulos. Superficie pleural y pericardio sin alteraciones. Corazón de tamaño normal. Calcificaciones en anillo valvular aórtico. Grandes vasos mediastínicos de calibre y trayecto normales. Placas calcificadas aorticas. No se observan linfonodos mediastínicos aumentados de tamaño. En el cuerpo vertebral de T2, se identifica una imagen hipodensa con trabeculado interno compatible con hemangioma. Esqueleto torácico sin lesiones traumáticas ni infiltrativas.
Impresión: Control nódulos pulmonares bilaterales inespecíficos, sin variaciones de tamaño. Ateromatosis aortica.